DESCRIPCIÓN DE HALLAZGOS: Examen técnicamente adecuado, con buena opacificación de la arteria pulmonar y sus ramas. Artefacto de respiración del paciente. Pequeños defectos de llene parciales en las arterias segmentarias basales anterior y lateral del lóbulo inferior izquierdo, que pudiesen corresponder a trombos agudos. Tronco de la arteria pulmonar de 24 mm de diámetro. Cámaras cardiacas de tamaño conservado, con relación VD/VI < 1. Grandes vasos mediastínicos de trayecto y calibre habitual. No se observan linfonodos mediastínicos aumentados de tamaño. Superficies pleurales y pericardio sin alteraciones. Árbol traqueo-bronquial principal permeable. Tubo traqueal con extremo distal bien posicionado, a 36 mm de la carina. Focos de condensación - atelectasia en los segmentos basales posteriores de ambos lóbulos inferiores. Otro pequeño foco de condensación en el segmento posterior del lóbulo superior derecho. Finas bandas atelectásicas en el segmento apical y anterior de lóbulo superior derecho y en los segmentos superiores de ambos lóbulos inferiores. Esqueleto torácico sin lesiones de aspecto agresivo..
IMPRESIÓN: Pequeños defectos de llene parciales en ramas segmentarias del lóbulo inferior izquierdo, pudiese corresponder a trombos agudos o artefactos por flujo. Focos de condensación - atelectasia bibasales y pequeño foco de condensación en lóbulo superior derecho.